Informe de TC de tórax

Antecedentes clínicos:
Hiponatremia. Obs TU pulmonar.

Descripción de hallazgos:
Tráquea y bronquios permeables. Leve engrosamiento bronquial bilateral. Pulmones hipoinsuflados, sin focos de condensación. Disminución de calibre de bronquio fuente y especialmente el bronquio intermediario con colapso parcial en la espiración forzada, lo que puede estar en contexto de una broncomalacia. Patrón en mosaico que se modifica levemente en la espiración. Bandas atelectásicas subsegmentarias basales bilaterales. No se observan masas ni nódulos sospechosos. Superficies pleurales normales, sin derrame. Raíz aórtica normal. Aorta ascendente aumentada de calibre, mide hasta 47 mm. La dilatación compromete hasta la región proximal del cayado (nacimiento del tronco braquicefálico) donde mide 42 mm. El cayado a la altura el nacimiento de la carótida izquierda mide mide 32 mm y la aorta descendente 28 mm. Aumento calibre del tronco de la arteria pulmonar, mide 36 mm. No se observan evidentes trombos en la circulación pulmonar. Corazón aumentado de tamaño. Calcificaciones en el anillo de la válvula mitral. Aneurisma del septum interauricular. Aterosclerosis aórtica. No se observan adenopatías hiliares o mediastínicas. Linfonodos cervicales inferior y axilares normales. Fractura por aplastamiento del cuerpo vertebral de T12. Leve desplazamiento del muro posterior hacia el canal raquídeo.

Impresión diagnóstica:
Examen sin evidencias de enfermedad neoplásica en el tórax. Cardiomegalia. Signos de hipertensión pulmonar. Dilatación aneurismática de aorta ascendente.